TC de tórax
Hallazgos: Árbol tráqueo-bronquial principal permeable. Banda atelectásica basal izquierda. Nódulo sólido de 3 mm en el segmento anterior del lóbulo superior derecho (imagen 101). Nódulo sólido de 2 mm en el segmento basal posterior del lóbulo inferior derecho (imagen 205). Nódulo sólido de 3 mm en segmento lingular inferior de lóbulo superior izquierdo (imagen 179). Nódulo sólido de 3 mm en segmento basal anteromedial del lóbulo inferior izquierdo (imagen 206). Grandes vasos mediastínicos de trayecto y calibre normal. Placas calcificadas en arco aortico. No se observa derrame pleural. No se observa linfonodos mediastínicos aumentados de tamaño. Corazón de tamaño normal, sin derrame pericárdico
Impresión: Nódulos pulmonares de naturaleza indeterminada.